DESCRIPCIÓN DE HALLAZGOS: Vía aérea principal permeable. Trazas de enfisema centroacinar. Cambios postquirúrgicos caracterizados por resección parcial del lóbulo inferior derecho, suturas metálicas y opacidad pleuroparenquimatosa de aproximadamente 28 mm. Se compara con PET CT de 15/01/19, el cual evidencia idénticos cambios postquirúrgicos, sin focos pulmonares hipermetabólicos de carácter sospechoso. No se evidencian nódulos sospechosos. Bandas atelectásicas basales bilaterales. No se identifica imágenes de condensación. No se aprecia derrame pleural. Corazón de tamaño normal. Calcificación de vasos coronarios. No se observa derrame pericárdico. Grandes vasos mediastínicos permeables, de calibre normal. Ateromatosis aórtica y de vasos supraaórticos. Adenopatías aortopulmonar de 10 mm y periesofágica de 8 m, No se observa lesiones óseas destructivas. Aumento de densidad y menor altura de la plataforma superior del cuerpo vertebral C7 compatible con fractura. Fractura antigua del aspecto anterolateral del sexto arco costal derecho. Hemangioma en cuerpo vertebral T9. Bocio heterogéneo con extensión intratorácica paratraqueal derecha, sin cambios significativos.
IMPRESIÓN: Cambios post-metastasectomía en LID, según lo descrito. Adenopatías aortopulmonar y periesofágica sin variaciones. Resto del estudio sin cambios.